Informe de TC de tórax
Hallazgos: Árbol tráqueo-bronquial principal permeable. Grandes vasos mediastínicos de trayecto y calibre normal. Tronco de arteria pulmonar de calibre normal, mide 22 mm. Pulmones bien insuflados, sin imágenes de condensación. Numerosos nódulos sólidos bilaterales, de hasta 7mm uno de ellos cavitado. No se observa derrame pleural. No se observa linfonodos mediastínicos aumentados de tamaño. Linfonodos calcificados subcarinales. Corazón de tamaño normal. No se observa derrame pericárdico. Ateromatosis calcica aórtica. Nódulos tiroídeos bilaterales. Esófago con contenido. Hernia hiatal.
Impresión diagnóstica: Los nódulos descritos son sugerentes de implantes secundarios. Nódulos tiroideos bilaterales, que se sugieren estudiar en forma dirigida. Hernia hiatal. Ateromatosis calcica aórtica.